Informe de TC de tórax

Hallazgos:
Árbol traqueo-bronquial principal permeable. Leve engrosamiento de paredes bronquiales bilateral. Leve enfisema centrolobulillar y paraseptal. Tenues opacidades nodulares centrolobulillares en los lóbulos superiores y aumento atenuación en vidrio esmerilado con patrón en mosaico en las regiones basales. No se observan signos de fibrosis. No se observan imágenes de condensación Nódulo subpleural de 3 mm (imagen 80) en segmento apicoposterior de LSI. Nódulo calcificado de 3 mm (imagen 115) en segmento posterior de LSD, benigno. Nódulos cisurales, compatibles con linfonodos intrapulmonares. Superficies pleurales y pericardio sin alteraciones. Corazón de tamaño normal. Placas cálcicas en vasos coronarios. Grandes vasos mediastínicos de trayecto y calibre normales. Ateromatosis cálcica de cayado y aorta descendente. No se observan linfonodos mediastínicos ni axilares aumentados de tamaño. Esqueleto torácico sin lesiones infiltrativas ni traumáticas evidentes

Impresión:
Leve enfisema pulmonar. Signos de enfermedad intersticial posiblemente relacionada al tabaco. Pequeño nódulo pulmonar en LSI, inespecífico. Ateromatosis aortocoronaria.